Informe de TC de tórax

Antecedentes:
CA gástrico operado en tratamiento con quimioterapia. Lesión hepática subcapsular.

Descripción de hallazgos:
Las imágenes nodulares pulmonares descritas previamente no han variado. No han aparecido nódulos sospechosos. No hay derrame pleural. Corazón y grandes vasos sin variaciones. Persiste linfonodo paratraqueal derecho levemente aumentado de tamaño, sin variación. No se observan adenopatías cervicales o supraclaviculares. Estructura ósea con cambios degenerativos e imágenes escleróticas de cuerpos vertebrales que tan visible previamente.

Impresión:
Examen sin cambios al comparar con estudio anterior.